Descripción de hallazgos: Tráquea y bronquios principales de calibre conservado y permeables. Tronco de la arteria pulmonar de calibre normal (26 mm ). Arco aórtico y vasos supra aórtico de calibre conservado y permeables. Linfonodos mediastínicos aumentados de tamaño, paratraqueales, paraaorticos, prevasculres, subcarinales, paracardiacos y de la cadena mamaria interna derecha. Cavidades cardíacas sin alteraciones. No se observa derrame pericárdico. Leve neumotórax izquierdo. Moderado derrame pleural bilateral, mayor a derecha. Opacidades en vidrio esmerilado en ambos lóbulos superiores. Condensaciones atelecásicas de los segmentos basales bilaterales. No se observa engrosamiento pleural.